Descripción de hallazgos:
Árbol traqueo-bronquial principal permeable. Pulmones adecuadamente insuflados, sin imágenes de condensación ni nódulos. Bandas atelectásicas bibasales. Superficies pleurales y pericardio sin alteraciones. Corazón de tamaño normal. Grandes vasos mediastínicos de trayecto y calibre normales. Como variante se observa arteria carótida común izquierda de origen bovino. No se observan linfonodos mediastínicos aumentados de tamaño. Fracturas por aplastamiento antiguas en cuerpos vertebrales 6° y 7°. Fracturas de aspecto antiguas en arcos costales izquierdos 7° al 10°, con placas y tornillos de osteosintesis en el 7° y 8° arcos costales. Fractura consolidada en clavícula derecha.

Impresión diagnóstica:
Examen sin evidencia de lesión traumática aguda.